Tomografía computada de tórax
Hallazgos: Árbol tráqueo-bronquial principal permeable. Grandes vasos mediastínicos de trayecto y calibre normal. Aterosclerosis aórtica. Pulmones bien insuflados, sin imágenes de condensación. Se observan dos pequeños nódulos de 3 y 6 mm en LII y LSD, de aspecto indeterminado. Banda atelectásica basal izquierda. Dilatación bronquial cilíndrica y varicosa en el segmento anterior y posterior del lóbulo superior derecho. En el lóbulo medio con atelectasia y en el segmento basal lateral del lóbulo inferior derecho. Hay leve dilatación también en la língula. No se observa derrame pleural. No se observa linfonodos mediastínicos aumentados de tamaño. Corazón de tamaño normal. Ateromatosis cálcica de aorta y arterias coronarias.
Impresión: Bronquiectasias cilíndricas y varicosas principalmente derechas. Pequeños nódulos pulmonares de aspecto indeterminado. Ateromatosis cálcica de aorta y arterias coronarias.